Hallazgos:
Árbol traqueobronquial principal permeable. Pulmones parcialmente insuflados, sin imágenes de condensación ni nódulos sospechosos. Leve enfisema centroacinar de predominio en lóbulos superiores. Áreas parcheadas de tenue atenuación en vidrio esmerilado con un gradiente hacia las bases con algunas bronquiectasias por tracción aisladas. No se observa panal. Superficies pleurales y pericardio sin alteraciones. Corazón de tamaño normal. Calcificaciones en el plano valvular aórtico y en arterias coronarias. Grandes vasos mediastínicos de trayecto y calibre normales. Ateromatosis aórtica parcialmente calcificada. No se observan linfonodos mediastínicos aumentados de tamaño. Anterior y levemente lateralizado a derecha en el mediastino anterior se identifica un nódulo lobulado, de 26 x 15 x 26 mm de diámetro, de bordes bien definidos, con densidad líquida y que no presenta realza tras la administración del medio de contraste. Fracturas en la unión costo condral de las 6° y 7° costillas derechas, no desplazadas, con signos de consolidación inicial. Espondilosis y osteocondrosis de la columna dorsal.

Impresión diagnóstica:
Enfisema centroacinar. Signos enfermedad pulmonar intersticial con algunos elementos de fibrosis y patrón radiológico indeterminado. Ateromatosis aórtica y coronaria. Fracturas costales derechas, con signos de consolidación inicial. Se sugiere controlar entre 6 y 12 meses.